TOMOGRAFÍA COMPUTADA DE TÓRAX
HALLAZGOS: En el territorio vascular pulmonar no se observan defectos de llene que sugieran tromboembolismo. El tronco de la arteria pulmonar es de calibre normal, mide 27 mm. Corazón de tamaño normal. La relación ventrículo derecho-ventrículo izquierdo es menor de uno. Aorta torácica de trayecto y calibre conservado. No se observan adenopatías hiliares o mediastínicas. Tráquea y bronquios permeables, de calibre conservado. Leve engrosamiento bronquial bilateral. No se observan focos de condensación ni nódulos sospechosos. Areas de menor atenuación en el parénquima pulmonar con tenue disminución de vascularización en estas mismas zonas con aspecto en mosaico de perfusión, que en cortes espirativos se demuestra corresponden a atrapamiento aéreo. No se observa derrame pleural. No se identifican lesiones óseas.
IMPRESIÓN: Examen negativo para tromboembolismo pulmonar. Extenso atrapamiento aéreo en mosaico del parénquima pulmonar compatible con patología obstructiva de la vía aérea.